TC DE TÓRAX

HALLAZGOS:
Examen técnicamente adecuado, con buena opacificación de la arteria pulmonar y sus ramas. No se observan defectos de llene en el árbol arterial pulmonar compatibles con trombos. Tronco de la arteria pulmonar aumentada de calibre, mide 40 mm de diámetro. Leve dilatación de cavidades derechas, con signos de hipertrofia ventricular derecha. El resto de los grandes vasos mediastínicos son de calibre y trayecto normales. Discreta ateromatosis calcificada aórtica. Calcificaciones en vasos coronarios. Persisten las adenopatías paratraqueales, prevasculares y subcarinales de hasta 16 mm. No se observa derrame pleural. Pericardio sin alteraciones. Vía aérea central permeable. Ha progresado el extenso compromiso parenquimatoso fibrosante pulmonar, con disminución de los volúmenes pulmonares y aumento del retículo subpleural asociado a bronquiectasias y bronquiolectasias por tracción, con aumento de las áreas de panalización, que ahora demuestran una gradiente ápico basal algo más evidente. También existe aumento de las áreas de atenuación en vidrio esmerilado difuso, que comprometen prácticamente todo el parénquima pulmonar. Esqueleto torácico sin lesiones traumáticas ni infiltrativas evidentes. Cambios degenerativos multisegmentarios.

IMPRESIÓN:
Examen sin evidencias de tromboembolismo pulmonar. Progresión de enfermedad pulmonar difusa fibrosante, con patrón UIP. Aumento de las áreas de opacidad en vidrio esmerilado que impresiona en contexto de enfermedad de base, parece menos probable infección sobreagregada. Signos de hipertensión pulmonar, con hipertrofia ventricular derecha. Ateromatosis aortocoronaria.